Informe de TC de tórax

Hallazgos:
Árbol traqueo-bronquial principal permeable. Engrosamiento difuso de las paredes bronquiales y algunas impactaciones mucosas en la vía aérea distal del lóbulo inferior derecho. Banda atelectásicas en el lóbulo superior derecho y lóbulo inferior izquierdo. Opacidades en vidrio esmerilado peribroncovasculares en el lóbulo superior derecho, lóbulo medio y lóbulos inferiores, algunas confluentes. No se observan imágenes de condensación ni nódulos sospechosos. Superficies pleurales y pericardio sin alteraciones. Corazón de tamaño normal. Calcificación valvular aórtica. Grandes vasos mediastínicos de calibre y trayecto conservado. Calcificaciones parietales del arco aórtico y aorta descendente. No se observa adenopatías. Nódulo sólido de contornos lobulados hiperdenso en el mediastino prevascular, de 25 mm en su eje mayor. Secuelas de fracturas de arcos de la 8ª, 9ª,10ª y 11a costillas izquierdas. Cambios degenerativos de columna dorsolumbar, asociado a aplastamiento en cuña de cuerpo vertebral de T8. Leve acuñamiento de L1. Pequeña hernia hiatal por deslizamiento. Nódulos exofíticos renales derechos, posiblemente quistes.

Impresión:
Focos de vidrio esmerilado pulmonares bilaterales, posiblemente de origen inflamatorio. Nódulo mediastínico superior prevascular, puede ser de origen tiroideo. Ateromatosis aórtica. Acuñamiento vertebral dorsal medio.